Informe de TC de tórax
Descripción de hallazgos: Tráquea y bronquios principales de calibre conservado, permeables. Enfermedad pulmonar difusa con signos de fibrosis (panal y bronquiolectasias por tracción), de distribución cortical y predominio basal. No observo focos de condensación ni nódulos pulmonares mayores a 3mm. Corazón aumentado de tamaño. Grandes vasos mediastínicos de calibre y trayecto conservado. Se observan algunas calcificaciones parietales en arco aórtico. Adenopatías supraclaviculares, paraaórticas, subaórticas, paratraqueales superiores e inferiores que miden hasta 12 mm en el eje corto. Nódulo suprarrenal izquierdo de 12 mm y 13 UH.
Impresión: Enfermedad pulmonar intersticial difusa fibrosa, con patrón UIP. Nódulo suprarrenal izquierdo, caracterizar con TC de abdomen con contraste.